TC de tórax
Hallazgos: Examen técnicamente adecuado, con buena opacificación de la arteria pulmonar y sus ramas. No se observan defectos de llene en el árbol arterial pulmonar compatibles con trombos. Tronco de la arteria pulmonar de 34 mm de diámetro. Leve aumento de calibre de arterias segmentarias pulmonares. Cámaras cardiacas de tamaño conservado, con relación VD/VI < 1. Aorta de trayecto y calibre conservados, con escasas placas ateromatosas calcificadas. No se observan linfonodos mediastínicos aumentados de tamaño. Derrame pleural laminar bilateral. Atelectasias subsegmentarias bibasales. Tráquea y bronquios principales permeables. No se observa imágenes de condensación ni nódulos de aspecto sospechoso. Esqueleto torácico sin lesiones traumáticas ni infiltrativas evidentes. Cambios degenerativos en la columna dorsal. Catéter venoso central con extremo distal en la vena cava superior.
Impresión: Examen sin evidencias de tromboembolismo pulmonar. Signos sospechosos de hipertensión pulmonar. Atelectasias subsegmentarias bibasales.